HALLAZGOS: Árbol traqueo-bronquial principal permeable. No se observan imágenes de condensación ni nódulos sospechosos. Finas atelectasias lineales basales. Derrame pleural derecho laminar. Derrame pericárdico de leve cuantía. Corazón de tamaño normal. Grandes vasos mediastínicos de trayecto y calibre normales. No se observan linfonodos mediastínicos aumentados de tamaño. Tampoco se evidencian signos de mediastinitis. No hay coelcciones ni presencia de gas. Quiste renal izquierdo de 38 mm de aspecto simple.
IMPRESIÓN DIAGNÓSTICA: Finas atelectasias lineales basales. Derrame pleural derecho laminar. Derrame pericárdico de leve cuantía.